INFORME DE TC DE TÓRAX
HALLAZGOS: Extenso derrame pleural derecho, con atelectasia y condensación global del lóbulo inferior. Condensación del global del lóbulo inferior izquierdo, disminuido de volumen. Focos parcheados de condensación y atenuación en vidrio esmerilado en ambos lóbulos superiores y lóbulo medio. Tráquea y bronquios principales permeables. Tubo endotraqueal en posición adecuada. Corazón de tamaño normal. Pericardio fino. Catéter yugular y subclavio derecho con su extremo distal en vena cava superior.